Informe de TC de tórax

Hallazgos:
Se logra adecuado contraste a nivel de arteria pulmonar y ramas segmentarias. No se observan defectos de llenado sugerentes de trombos.Arteria pulmonar a nivel de la bifurcación mide 34mm. Corazón aumentado de tamaño, con cámaras cardiacas de adecuada proporción entre ellas, sin desviación de septo y con relación VD/VI de 1. Leve derrame pericárdico. Árbol tráqueo-bronquial principal permeable. Grandes vasos mediastínicos de trayecto y calibre normal. Atelectasias segmentarias de lóbulo inferior izquierdo. No se visualizan nódulos. Leve derrame pleural bilateral. No se observa linfonodos mediastínicos aumentados de tamaño. Lipomatosis mediastinica.

Impresión diagnóstica:
Examen negativo para tromboembolismo pulmonar. Cardiomegalia. Signos de hipertensión pulmonar. Atelectasia bibasal, leves derrames pleural y pericardico.